Descripción de hallazgos:
Vía aérea principal permeable con algunas secreciones traqueales y en bronquios principales. Pulmones adecuadamente insuflados con un patrón en mosaico de perfusión que presenta atrapamiento aéreo, de distribución difusa, de predominio en ambas bases, sin cambios significativos con respecto estudio previo disponible. Nódulos sólidos estables de 6 mm y 3 mm en los segmentos superior y basal anterior del LID (178 y 206) y de 6 mm en el segmento basal posterior del LII (200) Finas bandas atelectásicas subsegmentarias hacia los segmentos basales posteriores, língula y segmentos anteriores de ambos lóbulos superiores. No se observan imágenes de condensación. Superficies pleurales y pericardio sin alteraciones. Corazón de tamaño normal. Ateromatosis coronaria. Los vasos mediastínicos de trayecto conservado. El tronco de arteria pulmonar mi de 30 mm. Ateromatosis parcialmente calcificada de aorta y vasos supraaórticos. No se observan linfonodos mediastínicos libres de 10 mm. Esqueleto torácico sin lesiones agresivas. Clip quirúrgico en lecho vesicular.

Impresión:
de atenuación en mosaico sin criterios de especificidad. Este signo puede ser observado en patología obstructiva de la vía aérea y enfermedad intersticial. Estabilidad en el tamaño de los nódulos pulmonares. Ateromatosis coronaria, aórtica y de vasos supra- aórticos.